TOMOGRAFÍA COMPUTADA DE TÓRAX
DESCRIPCIÓN DE HALLAZGOS: Árbol traqueo bronquial principal permeable. Varios nódulos pulmonares bilaterales, de distribución aleatoria, sin cambios significativos. No se observa focos de consolidación. Leve enfisema centrolobulillar. Grandes vasos mediastínicos de trayecto y calibre conservados, placas de ateroma parcialmente calcificadas parietales aórticas. Leve dilatación de arterias bronquiales. Corazón de tamaño normal. No se observa adenopatías. No se observan lesiones traumáticas ni infiltrativas en esqueleto torácico. Reservorio de quimioterapia subcutáneo pectoral derecho, con extremo distal de catéter en vena cava superior. Pequeño nódulo hipodenso tiroideo derecho. Hernia diafragmática posterior izquierda con contenido adiposo, sin signos de complicación.
IMPRESIÓN DIAGNÓSTICA: Nódulos pulmonares sin cambios significativos. Enfisema pulmonar leve. Ateromatosis aórtica.